Informe de TC de tórax

Hallazgos:
Árbol traqueo-bronquial principal permeable, de paredes finas. Quistes pulmonares difusos con gradiente apico-basal de predominio basal, de pared fina, de distintos tamaños, sin aéreas de respeto evidentes, comprometen los recesos costofrénicos. No asociado a signos de fibrosis. Leve patrón en vidrio esmerilado en los lobulos inferiores de predominio basal. No se observan nódulos pulmonares mayores de 4mm. Superficies pleurales y pericardio sin alteraciones. Corazón de tamaño normal. Calcificaciones gruesas en el anillo de la válvula mitral y periféricas en la válvula aórtica. Grandes vasos mediastínicos de trayecto de normal. Placas ateromatosas calcificadas de la aorta en todos sus segmentos, de la arteria subclavia izquierda, el tronco arterial braquiocefálico distal, y el origen de la arteria subclavia derecha. Placas de calcio en arterias coronarias. No se observan linfonodos mediastínicos aumentados de tamaño. Esqueleto torácico sin lesiones.

Impresión:
Enfermedad pulmonar quística inespecífica. Moderada ateromatosis calcificada aorto-coronaria y de vasos supraaórticos.